Hallazgos:
Árbol traqueo-bronquial permeable. Secreciones en el lumen de la tráquea. Pulmones hipoinsuflados y artefactuado por movimiento respiratorio, que disminuye calidad del estudio. Nódulos pulmonares sólidos bilaterales de distribución al azar (al menos 6), distintos tamaños, que varían entre 2 y 6 mm, este último, en el segmento lateral del lóbulo medio. Derrame pleural bilateral moderado, mayor a izquierda. Superficie pericardio sin alteraciones. Corazón de tamaño normal. Calcificaciones de las paredes aorticas y coronarias. Grandes vasos mediastínicos de calibre y tamaño normal. Linfonodos mediastínicos de hasta 10 mm. Esqueleto óseo sin lesiones infiltrativas. Espondilosis dorsal, ostecondrosis y acuñamiento de T11. Imagen con densidad metálica en mediastino anterior.

Impresión diagnóstica:
Nódulos pulmonares bilaterales, que pueden corresponder a diseminación secundaria. Derrame pleural bilateral moderado. Acuñamiento vertebral dorsal. Ateromatosis aortocoronaria.